Informe de TC de tórax

Hallazgos:
Examen técnicamente adecuado, con buena opacificación de la arteria pulmonar y sus ramas. No se observan defectos de llene en el árbol arterial pulmonar compatibles con trombos. Tronco de la arteria pulmonar de 29 mm de diámetro. Cámaras cardiacas de tamaño conservado, con relación VD/VI < 1. Leve dilatación de la aorta ascendente, mide hasta 45mm en la unión sinotubular. Escasas placas de ateroma parcialmente calcificadas en la aorta y origen de la arteria subclavia izquierda. Resto de los grandes vasos mediastínicos sin alteraciones No se observan linfonodos mediastínicos aumentados de tamaño. Superficies pleurales y pericardio sin alteraciones. Árbol traqueo-bronquial principal permeable. Bronquiectasia cilíndrica en segmento medial del lóbulo medio. Pulmones adecuadamente insuflados, sin imágenes de condensación ni nódulos. Escasas atelectasias subsegmentarias bibasales. Pequeña hernia de Bochdalek izquierda. Cambios degenerativos multisegmentarios de la columna dorsolumbar. Clips quirúrgicos en el lecho vesicular

Impresión diagnóstica:
Examen sin evidencias de tromboembolismo pulmonar. Bronquiectasia cilíndrica del lóbulo medio. Ectasia de la aorta ascendente. Ateromatosis aórtica y de vasos supra aórticos.